Descripción de hallazgos:
Pulmones hipoinsuflados y con artefacto de movimiento respiratorio.- Árbol traqueobronquial principal permeable. Atelectasia parcial del lóbulo inferior izquierdo y subsegmentaria basal derecha y lingular. No se observa focos de condensación. Pequeños nódulos pulmonares derechos de hasta 3 mm (4). Derrame pleural laminar izquierdo. Vasos supraaórticos elongados. Grandes vasos mediastínicos de calibre conservado. Extensa ateromatosis cálcica de vasos supraaórticos, aorta y arterias coronarias. Corazón de tamaño conservado. No se observa derrame pericárdico. Calcificación del anillo mitral. Adenopatía paratraqueal superior derecha de 13 mm. Tiroides aumentada de tamaño, con múltiples nódulos hipodensos, parcialmente calcificados. Calcificación mamaria derecha de 2 mm. Fracturas por aplastamiento de cuerpos vertebrales de la unión dorsolumbar, con leve pérdida de alineación del muro posterior vertebral. Sin lesiones óseas de aspecto agresivo. Dilatación de la vía biliar intrahepática. Adelgazamiento parenquimatoso renal bilateral.

Impresión diagnóstica:
Pequeños nódulos pulmonares derechos, de naturaleza indeterminada. Adenopatía paratraqueal superior derecha. Derrame pleural laminar izquierdo. Atelectasia parcial del LII. Ateromatosis de vasos supraaórticos, aorta y coronarias. Bocio nodular. Fracturas por aplastamiento de cuerpos vertebrales dorsolumbares.